TC de tórax

Hallazgos:
Adecuado contraste de la arteria pulmonar y ramas principales. No se observa defectos de llene sugerentes de trombos. Tronco de la arteria pulmonar de calibre normal, mide 20 mm. Corazón de tamaño conservado, con una relación ventrículo derecho-ventrículo izquierdo menor a 1. Aorta permeable y de calibre normal. No se observa linfonodos mediastínicos aumentados de tamaño. Pulmones bien insuflados, sin imágenes de condensación. No se observa derrame pleural ni neumotórax. Nódulo hipodenso tiroídeo izquierdo de 4 mm.

Impresión:
Examen sin evidencias de tromboembolismo pulmonar. Pequeño nódulo tiroídeo izquierdo.